Informe de TC de tórax
Hallazgos: Tráquea y bronquios permeables, de calibre normal. Engrosamiento bronquial de predominio en el lóbulo inferior derecho. Bandas parenquimatosas bibasales que corresponden atelectasias subsegmentarias o bandas cicatriciales. Superficies pleurales normales. Dilatación de aorta ascendente, con un diámetro máximo de 47 mm. Placas de ateroma en la pared aórtica, de arteria subclavia izquierda. La medidas de la aorta son las siguientes: Anillo valvular: 20 mm. Región sinusal: 34 mm. Aorta ascendente 47 mm. Cayado aórtico. 30 mm. Aorta descendente proximal: 28 mm. Circulación pulmonar conservada. Corazón de tamaño normal. No se observan linfonodos mediastínicos aumentados de tamaño. Nódulo tiroideo izquierdo de 10 mm.
Impresión: Aneurisma de aorta ascendente.